TC DE TÓRAX
HALLAZGOS: Aorta torácica de calibre y trayecto conservados en todos sus segmentos. Medidas de la aorta: Segmento Medida (mm) Anillo valvular aórtico 25 x 21 Porción sinusal 28 x 26 x 24 Unión sino-tubular 26 x 28 Aorta ascendente proximal 35 x 33 Aorta ascendente distal 34 x 34 Arco aórtico transverso 30 x 25 Arco aórtico distal 26 x 23 Istmo 22 x 24 Aorta descendente 22 x 23 Aorta infradiafragmática 26 x 22 Aorta a la altura del tronco celíaco 26 x 24 Como variante anatómica normal se observa origen común del tronco arterial braquiocefálico y de la arteria carótida común izquierda. No se identifica signos de disección aórtica, hematoma intramural ni úlcera penetrante. Extensa ateromatosis calcificada aórtica, arteria coronaria izquierda, y de los troncos supraaórticos. La AC común izquierda se encuentra ocluida completamente por contenido hipodenso desde 13 mm del origen hacia distal, extendiéndose a la arteria carótida interna izquierda, la que presenta una extensa calcificación en su porción cervical distal. Arterias subclavias permeables en los segmentos en valorables, la derecha de menor tamaño. El compromiso ateromatoso del origen del tronco braquiocefálico es mayor a 50%. Dilatación de arterias bronquiales desde aorta descendente, alcanzando hasta 4 mm en la que se dirigen hacia la región cervical derecha. Tronco de la arteria pulmonar de 23 mm de diámetro. Cardiomegalia leve. Adenopatías mediastínicas paratraqueales superiores derechas e hiliares derechas de hasta 14 mm. No se observa derrame pleural ni pericárdico. Árbol traqueo-bronquial principal permeable. Opacidades periféricas posteriores en segmentos de declive, probablemente por hipoinsuflación, asociado a importante artefacto de moviento respiratorio. En estas condiciones, no se observa focos de condensación ni nódulos sospechosos. Esqueleto torácico sin lesiones óseas traumáticas o destructivas. Tiroides aumentada de tamaño, con pequeños nódulos bilaterales. Pequeño foco de adelgazamiento del parénquima renal izquierdo de aspecto cicatricial.
IMPRESIÓN: Oclusión completa de AC común y arteria carótida interna a izquierda. Ateromatosis calcificada aórtica, coronaria y de troncos supraaórticos, con estenosis significativa del origen del tronco arterial braquiocefálico. Cardiomegalia leve. Adenopatías mediastiniacas e hiliares derechas. Dilatación de arterias bronquiales. Bocio nodular.